Tomografía computada de tórax
Descripción de hallazgos: Vía aérea principal permeable. Banda parenquimatosa fibrocicatricial en el segmento apical del lóbulo superior derecho que determina bronquiolectasias por tracción. Opacidades parcheadas en vidrio esmerilado en ambos lóbulos superiores y pequeños focos de condensación peribroncovasculares en el segmento superior del lóbulo inferior izquierdo. Atelectasia completa del lóbulo medio. Atelectasia en banda lingular. Severo derrame pleural derecho con componente cisural, de densidad líquido y sin signos de loculación que determina atelectasia parcial del lóbulo inferior derecho. Leve derrame pleural izquierdo. Dilatación del VI. Marcapasos peso en los del tejido celular subcutáneo prepectoral izquierdo con tres electrodos distales en orejuela, aurícula y ventrículo derechos. Calcificaciones coronarias. Calcificaciones en plano valvular aórtico y mitral. Severo derrame pericárdico. Grandes vasos mediastínicos permeables de calibre normal. Origen común de carótida izquierda de tronco braquiocefálico derecho como variante. Placas de ateroma parcialmente calcificadas aórticas y supraaórticos. Adenopatías axilares izquierdas de hasta 15 mm. No se observan adenopatías mediastínicas. Nódulos tiroideos bilaterales, el mayor tamaño a izquierda parcialmente calcificado de 25 mm. No se observa lesiones óseas de aspecto agresivo.
Impresión: Pequeñas opacidades en vidrio esmerilado bilaterales y focos de condensación del LII, de aspecto inflamatorio-infeccioso. Cambios fibrocicatriciales del lóbulo superior derecho. Atelectasia del lóbulo medio. Severo derrame pleural derecho y leve izquierdo. Derrame pericárdico severo. Dilatación ventricular izquierda. Degeneración esclerótica valvular aórtica y mitral. Adenopatías axilares izquierdas, de naturaleza indeterminada. Ateromatosis aortocoronaria y supraaórtica. Nódulos tiroideos bilaterales.